Informe de TC de tórax

Hallazgos:
Se observan dos masas sólidas, una de 75 mm de diámetro mayor en el segmento superior y otra de 66 mm de diametro mayor en el segmento basal medial del lóbulo inferior derecho. Lesión lobulada que ocupa el bronquio del lobulo inferior. La lesión se ubica a 24 mm de la carina. Áreas en vidrio esmerilado hacia los segmentos basales del LID asociada a septos. La masa contacta con el esófago y pericardio, sin compromiso evidente de éstos. Se observan al menos cinco nódulos sólidos parenquimatosos, uno de 13 mm ubicado en el segmento medial del LMD, otro de 12 mm ubicado en el segmento basal medial del LID y tres adosados a la pleura, de hasta 9 mm en el segmento lateral del LMD y en el segmento basal posterior del LID. Grandes vasos mediastínicos de trayecto y calibre normal. Ateromatosis cálcica aórtica. No se observa derrame pleural. Engrosamiento pleural apical derecho. Dos linfonodos paratraqueales superiores derechos de 7 y 5 mm, linfonodo paratraqueal inferior dercho de 12 mm, linfonodo para aórtico de 7 mm, linfonodo subcarinal de 13 mm e hiliar derecho 13 mm. Linfonodo paracardiaco derecho de 6 mm. Corazón de tamaño normal. Esqueleto toráxico sin lesiones. Lesión hipodensa en lóbulo hepático derecho, de 17 mm con realce periférico. Lesión en parénquima esplénico, hiperdensa, de 17 mm. Dos lesiones hipodensas renales izquierdas de hasta 21 mm.

Impresión diagnóstica:
Los hallazgos descritos son compatibles con lesión neoplásica multifocal en lóbulo inferior derecho, con signos sugerentes de compromiso del conectivo linfático confinado a ese lóbulo. Nódulos sólidos parenquimatosos en el segmento medial del lóbulo medio derecho, segmento basal medial y basal posterior del lóbulo inferior derecho. Linfonodos mediastínicos, hiliares derechos y paracardiaco derecho aumentados de tamaño. Ateromatosis cálcica aórtica. Lesiones nodulares hepática y esplénica.